Tomografía computada de tórax
Hallazgos: Árbol tráqueo-bronquial principal permeable. Secreciones en tráquea y bronquios. Moderado engrosamiento bronquial bilateral, mayor en las regiones basales. Atelectasia parcial de lóbulo medio y LID con presencia de secreciones bronquiales centrales en el lóbulo inferior. No se observan focos de condensación. Pequeñas opacidades nodulares en vidrio esmerilado centrolobulillares predominantes en el pulmón derecho. Disminución de la densidad del parénquima en la periferia del LII que sugiere cambios obstructivos. Derrame pleural laminar derecho. Grandes vasos mediastínicos de trayecto y calibre normal. Placas de calcio en aorta y coronarias. Aorta ascendente de 34 mm de diámetro. Aorta descendente de 28 mm de diámetro. Tronco arteria pulmonar de 29 de diámetro. Corazón de tamaño normal. LInfonodos hiliares y mediastínicos de tamaño normal. Hernia hiatal por deslizamiento con el fondo y el cuerpo gástrico en el tórax.
Impresión: Signos inflamatorios y obstructivos de la vía aérea. Atelectasia del LM y LID. Derrame pleural laminar derecho. Ateromatosis aórtica y coronarias. Hernia hiatal por dslizamiento.